TOMOGRAFÍA COMPUTADA DE TÓRAX

DESCRIPCIÓN DE HALLAZGOS:
Traqueostomizado, con extremo de tubo a 46 mm de la carina. Árbol traqueo-bronquial principal permeable. Hipoinsuflación de los campos pulmonares asociado a atelectasias bibasales, de mayor magnitud a derecha. No se identifica imágenes de condensación ni nódulos sospechosos. Superficies pleurales y pericardio sin alteraciones. Corazón de tamaño normal. Grandes vasos mediastínicos de trayecto y calibre normales. No se observa linfonodos mediastínicos aumentados de tamaño. Esqueleto torácico sin lesiones traumáticas ni infiltrativas evidentes. Moderado neumomediastino y escaso enfisema partes blandas cervical.

IMPRESIÓN:
Moderado neumomediastino y escaso enfisema de partes blandas cervical.